Informe de TC de tórax
Hallazgos: Examen limitado por artefacto de movimiento respiratorio y estudio adquirido en espiración. Vía aérea principal permeable, con algunas secreciones en el lumen de la tráquea. Tubo traqueal con extremo a 50 mm de la carina. Focos de condensación y atelectasia que comprometen parte de los lóbulos inferiores. Opacidades en vidrio esmerilado pulmonares bilaterales de distribución en parche y predominio peribroncovascular. Leve engrosamiento del intersticio axial bilateral y septal. Leve derrame pleural bilateral mayor a derecha. No se observa neumotórax. Grandes vasos mediastínicos de calibre normal, con placas de ateroma calcificadas parietales aórticas y en troncos supraaórticos. Corazón de tamaño normal. Calcificaciones en arterias coronarias. Linfonodos paratraqueales superiores e inferiores bilaterales, prevasculares y subaórticos aumentados de tamaño hasta 20 mm en la región paratraqueal derecha. Catéter central con extremo en vena braquiocefálica derecha. Sonda enteral con extremo infradiafragmático.
Impresión diagnóstica: Focos de condensación y atelectasia bibasales. Algunos signos de edema intersticial pulmonar bilateral. Leve derrame pleural bilateral. Linfonodos mediastínicos aumentados de tamaño. Ateromatosis cálcica aórtica, de troncos supraaórticos y de arterias coronarias.